HALLAZGOS:
Árbol traqueo-bronquial principal permeable. Pulmones bien insuflados, no se observan imágenes de condensación ni nódulos. Pequeñas bandas de aspecto atelectásico basales bilaterales. No se observa derrame pleural. Corazón de tamaño normal. Pericardio sin alteraciones. Grandes vasos mediastínicos de trayecto y calibre normales. No se observan linfonodos mediastínicos aumentados de tamaño. Esqueleto torácico sin lesiones.

IMPRESIÓN DIAGNÓSTICA:
Pequeñas bandas de aspecto atelectásico subsegmentarias basales bilaterales probablemnete dadas por poca insuflación a este nivel.